Informe de TC de tórax
Descripción de hallazgos: Vía aérea principal permeable. No se observan imágenes de condensación ni nódulos sospechosos. Bandas atelectásicas basales izquierdas. Superficies pleurales y pericardio sin alteraciones. Corazón de tamaño normal. Grandes vasos mediastínicos permeables, de calibre normal. Adenopatías pequeñas en cadena mamaria interna izquierda y pericardiofrénicas de hasta 6 mm. No se observa lesiones óseas traumáticas ni destructivas en esqueleto torácico. Nódulo tiroideo de 6 mm en el lóbulo derecho.
Impresión diagnóstica: Pequeñas adenopatías en cadena mamaria izquierda y pericardiofrénicas, indeterminadas.. Nódulo tiroideo derecho.